Informe de TC de tórax
Hallazgos: Defectos de llene para arteria del segmento posterior del lóbulo superior derecho, basales, bilaterales y língula, compatibles con trombos. El tronco de la arteria pulmonar principal mide 27 mm. Corazón de tamaño normal. La relación ventrículo derecho- ventrículo izquierdo es menor de 1. Linfonodos mediastínicos e hiliares normales. Traquea y bronquios principales permeables, de calibre conservado. No se observan focos de condensación ni nódulos pulmonares mayores de 3 mm.
Impresión: Hallazgos compatibles con tromboembolismo pulmonar sin signos de sobrecarga ventricular derecha.